Hallazgos:
Vía aérea principal permeable, secreciones no obstructivas en bronquio fuente derecho y obstructivas en bronquios segmentarios superior y basales posterior y lateral del lóbulo inferior derecho. Leve dilatación bronquial cilíndrica difusa bilateral. Enfisema pulmonar paraseptal sustancial. Múltiples nódulos pulmonares centrolobulillares en los lóbulos inferiores, con morfología en "árbol en brote", predominan en las regiones posteriores y se acompañan de focos de condensación y vidrio esmerilado periféricos, especialmente a derecha. Grandes vasos mediastínicos permeables y de calibre normal. Calcificaciones parietales aórticas Catéter central izquierdo con extremo distal en vena cava superior. Corazón aumentado de tamaño por dilatación de las cámaras izquierdas, el VI presenta adelgazamiento anteroseptal apical, con imagen hipodensa subendocárdica. No se observa derrame pericárdico. Extensas calcificaciones en arterias coronarias. Líquido pleural laminar izquierdo. Pequeñas adenopatías de hasta 11 mm subcarinales e hiliares derechas. Sonda enteral avanzada a abdomen. Sin lesiones óseas de carácter agresivo.

Impresión:
Signos de bronquiolitis infecciosa de lóbulos inferiores, con mayor extensión y obstrucción bronquial por secreciones a derecha. Entre los diagnósticos diferenciales también considerar aspiración. Pequeñas adenopatías hiliares y mediastínicas derechas. Dilatación de cámaras cardíacas izquierdas, con secuela de infarto anteroseptal apical en VI. Ateromatosis aortocoronaria. Enfisema pulmonar.